Hallazgos: Signos de lobectomías media e inferior derecha, con aumento compensatorio del volumen pulmonar izquierdo. Árbol traqueobronquial principal permeable. No se observa focos de condensación. Pequeño nódulo pulmonar de 2 mm en el segmento posterior del lóbulo derecho (imagen 180), sin cambios desde 2017. No han aparecido nuevos nódulos. Mínima cantidad de líquido pleural residual en el receso costovertebral derecho. Corazón de tamaño normal, no se observa derrame pericárdico. Grandes vasos mediastínicos de trayecto y calibre normales. No se observa linfonodos mediastínicos aumentados de tamaño. Sin lesiones óseas de aspecto agresivo.
Impresión: Sin evidencias de diseminación secundaria.